Hallazgos: Traquea y bronquios principales permeables. Escaso contenido en bronquio fuente izquierdo. Tubo orotraqueal a 4,6cm de la carina. Moderado-severo derrame pleural bilateral, que determina atelectasia de ambos lobulos inferiores. El lobulo medio y los lobulos superiores sin focos de condensación. No se observa neumotorax. Corazón de tamaño normal. No hay derrame pericardio. Grandes vasos mediastínicos de calibre conservado, permeables. Ateromatosis calcificada de aorta torácica. Linfonodos mediastínicos menores a 7mm. Esófago con sonda en su interior con extremo distal en estomago.
Impresión: Derrame pleural moderado-severo bilateral con atelectasia de ambos lóbulos inferiores.